Tomografía computada de tórax

Hallazgos:
Examen técnicamente adecuado, con buena opacificación de la arteria pulmonar y sus ramas. No se observan defectos de llene en el árbol arterial pulmonar compatibles con trombos. Tronco de la arteria pulmonar de 19 mm de diámetro. Cámaras cardiacas de tamaño conservado, con relación VD/VI < 1. Grandes vasos mediastínicos sin alteraciones. No se observan linfonodos mediastínicos aumentados de tamaño. Superficies pleurales y pericardio sin alteraciones. Árbol traqueo-bronquial principal permeable. Múltiples pequeños focos de vidrio esmerilado periférico en ambos lóbulos inferiores. No se identifican focos de condensación ni nódulos sospechosos. Esqueleto torácico sin lesiones de aspecto agresivo.

Impresión:
Examen sin evidencias de tromboembolismo pulmonar. Pequeños focos de aumento de la densidad del parénquima pulmonar periféricos en ambos lóbulos inferiores. Hallazgos que pueden corresponder a neumopatía por germen atípico. Hallazgos considerados indeterminados para neumonía COVID 19.